TC de tórax
Hallazgos: Árbol traqueo-bronquial principal permeable. Engrosamiento bronquial bilateral. Disminución de volumen en las regiones superiores de ambos pulmones, asociado a bronquiectasias, más pronunciado en el pulmón izquierdo. No se observan nódulos pulmonares ni focos de condensación. Focos de menor densidad y vascularización en el parénquima compatible con bronquiolitis constrictiva. Superficies pleurales sin alteraciones. Grandes vasos mediastínicos de trayecto y calibre normales. Placas de ateroma calcificadas en aorta y arterias coronarias. Corazón de tamaño normal. Pericardio sin alteraciones. Linfonodos mediastínicos de tamaño normal. No se observan linfonodos axilares aumentados de tamaño. Dos clips metálicos en la axila izquierda. Nódulo tiroideo izquierdo de 14 mm.
Impresión: Cambios cicatriciales en las regiones superiores de ambos pulmones, asociado a bronquiectasias. Signos de bronquiolitis constrictiva. Ateromatosis cálcica aórtica y de arterias coronarias. Nódulo tiroideo izquierdo.